TC DE TÓRAX
HALLAZGOS: Tráquea y bronquios principales permeables. No se identifican imágenes de condensación. Bandas atelectásicas bibasales. Pequeño nódulo pulmonar de 4 mm en el lóbulo medio (imagen 192), inespecífico. Pericardio sin alteraciones. No se identifica derrame pleural. Corazón de tamaño normal. Grandes vasos mediastínicos de calibre y trayecto conservados. Escasas placas ateromatosas calcificadas en aorta descendente. No se observan linfonodos mediastínicos mayores de 10 mm. Linfonodo prevascular de 6 mm, inespecífico. Esqueleto torácico sin lesiones de aspecto destructivo ni infiltrativo evidentes.
IMPRESIÓN: Bandas atelectásicas bibasales. Leve ateromatosis aórtica. Pequeño nódulo pulmonar derecho, inespecífico.